TC de tórax
Hallazgos: Tráquea y bronquios principales permeables. No observo nódulos ni masas pulmonares, tampoco signos de compromiso pulmonar intersticial. No observo derrame pleural. Grandes vasos mediastínicos de calibre y trayecto normal, no hay adenopatías mediastínicas. Corazón de tamaño normal, no observo alteraciones en el pericardio.
Impresión: Examen sin hallazgos de significado patológico.